TC de tórax

Hallazgos:
Árbol tráqueo-bronquial principal permeable. Pulmones bien insuflados, sin imágenes de condensación ni nódulos mayores de 3mm. No se observa derrame pleural. Grandes vasos mediastínicos de trayecto normal. Dilatación de aorta ascendente y leve aumento de diámetro de tronco de arteria pulmonar, mide 30mm. Placas de ateroma calcificadas aórticas. No se observa linfonodos mediastínicos aumentados de tamaño. Corazón de tamaño normal. Pequeña hernia hiatal por deslizamiento. Aumento de volumen tiroideo izquierdo con calcificaciones y áreas nodulares hipodensas con extensión intratoracica a mediastino anterior. Calcificación periarticular de hombros.

Impresión:
Dilatación Aorta ascendente y tronco de arteria pulmonar. Ateromatosis cálcica de aorta torácica. Bocio nodular endotoracico. Pequeña Hernia hiatal.